Tomografía computada de tórax

Hallazgos:
Tráquea y bronquios principales permeables. No se identifican imágenes de condensación ni nódulos. Superficies pleurales y pericardio sin alteraciones. Corazón de tamaño normal. Ateromatosis cálcica del arco aórtico. Grandes vasos mediastínicos de trayecto y calibre conservado. No se identifican linfonodos mediastínicos aumentados de tamaño. Persisten sin cambios significativos las adenopatías hiliares bilaterales de hasta 10 mm. Esqueleto óseo torácico sin lesiones óseas de aspecto agresivo. Fractura consolidada del 9ª costilla izquierda sin cambios. Bocio multinodular.

Impresión diagnóstica:
Examen sin cambios significativos con respecto a estudio previo.